TC de tórax
Hallazgos: Arbol traqueo bronquial principal permeable. Se observa múltiples opacidades en vidrio esmerilado, de distribución peribronquial, que predominan en lóbulos superiores, particularmente en el pulmón izquierdo. Atelectasia subsegmentaria del segmento lateral del lóbulo medio. No se observan nódulos. No se observa derrame pleural ni pericárdico. Corazón de tamaño normal. No se observa linfonodos mediastínicos aumentados de tamaño. Osteopenia. Algunas lesiones con densidad de partes blandas en los cuerpos vertebrales de T11 y L2, con fractura por aplastamiento asociada. Acuñamiento del cuerpo vertebral de T6, signos de espondilosis dorsal. Lesión lítica del cuerpo esternal. Fractura costal derecha antigua. En el tejido subcutáneo a la altura de T9 se observa un nódulo redondeada y con centro hipodenso.
Impresión diagnóstica: Múltiples opacidades en vidrio esmerilado bilaterales, que pueden estar en contexto inflamatorio/infeccioso. Fracturas por aplastamiento de vertebras toracolumbares, con signos sugerentes de compromiso por enfermedad de base.